Descripción de hallazgos: Se observan signos de una enfermedad pulmonar difusa caracterizado por opacidades reticulares distribuídas en ambos campos pulmonares y bronquiolectasias por tracción y panalización de distribución parcheada que se manifiesta tanto en las regiones centrales como periféricas. A este patrón, se agrega un aumento de la densidad en vidrio esmerilado difuso con áreas de menor densidad que le dan aspecto en mosaico. Estas alteraciones presentan predominio en las regiones superiores y medias. No se observan focos de condensación. Opacidad nodular de 11 mm. en el lóbulo superior izquierdo, con gruesas calcificaciones, de aspecto residual. Ateromatosis aórtica y de arterias coronarias. Linfonodos mediastínicos prominentes, menores de 10 mm. Hernia hiatal por deslizamiento.
Impresión: Enfermedad pulmonar intersticial difusa con signos de fibrosis. Por su distribución y características puede corresponder a una neumonitis por hipersensibilidad crónica. Ateromatosis aórtica. Hernia hiatal.